Hallazgos:
Tubo traqueal bien situado, a aproximadamente 44 mm de la carina. Condensación y atelectasia combinada de lóbulo medio e inferior derecho, con imagen sugerente de tapón mucoso en el extremo distal del bronquio intermedio. Atelectasias subsegmentarias en ambos lóbulos izquierdos. Derrame pleural laminar a derecha Aorta torácica de calibre normal. Aumento calibre de la arteria pulmonar, sin cambios significativos con respecto al estudio previo. Corazón aumentado de tamaño. Calcificaciones en el anillo la válvula mitral. Calcificaciones parietales aórticas, vasos supraaórticos y en arterias coronarias, sin cambios. Escaso derrame pericárdico. Resto del estudio sin cambios.

Impresión:
Atelectasia combinada del LID y LM con imagen sugerente tapón mucoso del bronquio intermedio.